Informe de TC de tórax

Hallazgos:
Árbol traqueo-bronquial principal permeable. No se observa foco de condensación ni nódulos pulmonares. No se identifica derrame pleural ni pericardico. Corazón de tamaño normal. Grandes vasos mediastínicos de calibre conservado. Mínima ateromatosis aortica. No se observan linfonodos mediastínicos mayores de 10 mm. Esqueleto torácico sin lesiones óseas destructivas. Foco de enostosis en cuerpo vertebral T7. Cambios degenerativos dorsales. Cambios quirúrgicos en la unión gastroesofágica, con hernia hiatal por deslizamiento

Impresión:
Examen sin evidencia de diseminación torácica. Ateromatosis aortica. Hernia hiatal.